Hallazgos:
Árbol traqueo-bronquial principal permeable. Pulmones adecuadamente insuflados, sin imágenes de condensación. Disminución de tamaño del nódulo pulmonar sólido en segmento superior de la língula (imagen 162), actualmente mide 2 mm (antes 4 mm). Estabilidad del nódulo sólido poligonal de 2 mm del segmento basal anterior del LID (imagen 187), con aspecto de linfonodo intrapulmonar. No se observan otros nódulos pulmonares. Drenaje venoso pulmonar anómalo parcial del lóbulo superior derecho al aspecto posterolateral de la vena cava superior, ya conocido. Superficies pleurales y pericardio sin alteraciones. Corazón de tamaño normal. Grandes vasos mediastínicos de trayecto y calibre normales. No se observan linfonodos mediastínicos ni axilares aumentados de tamaño. Reservorio de quimioterapia pectoral derecho con extremo distal del catéter en vena cava superior. Esqueleto torácico sin lesiones infiltrativas ni traumáticas. Pequeños nódulos mamarios bilaterales con calcificación excéntrica. HALLAZGOS: Disminución de tamaño del pequeño nódulo de la língula. Resto del estudio sin variaciones significativas.